Hallazgos: Tráquea y bronquios principales permeables. No se observa focos de condensación. Dos nódulos de 3 mm en segmento apical del lóbulo superior derecho, de 4 mm en segmento medial del lóbulo medio, de 8 y 4 mm en el segmento superior del lóbulo inferior derecho, sin variaciones. Opacidad en vidrio esmerilado de 5 mm paracisural derecha y opacidad triangular de base pleural aplanada de 11 mm en segmento lateral del lóbulo medio, sin cambios. Nódulo calcificado de 2 mm en segmento superior del lóbulo inferior derecho, benigno. No se observa derrame pleural. No se identifica linfonodos mediastínicos aumentados de tamaño. Corazón de tamaño normal.
Impresión: Control de sarcoidosis. Nódulos pulmonares de naturaleza indeterminada, sin cambios.